Tomografía computada de tórax
Hallazgos: Artefactos de movimiento en el cuello, que degradan la calidad de la imagen. En estas condiciones, el tercio medio e inferior de la tráquea y árbol bronquial principal permeables. Bronquiectasias cilíndricas en lóbulo superior izquierdo, língula y lóbulo medio, y más severas en lóbulo inferior derecho donde se asocian a un foco de consolidación periférico. Numerosas opacidades centrolobulillares de distribución en árbol en brote en los segmentos comprometidos por bronquiectasias, reflejando impactación mucosa distal. Nódulo alargado con densidad de partes blandas de hasta 24 mm, en el segmento apical del lóbulo superior derecho, de bordes definidos. Una opacidad nodular en el segmento apical del lóbulo superior derecho, de 11 mm, correspondiente a impactación mucosa bronquial. Superficies pleurales y pericárdicas sin alteraciones. Grandes vasos mediastínicos de calibre y trayecto normales. Corazón de tamaño normal. No se observa linfonodos mediastínicos mayores de 10 mm de diámetro menor. Esqueleto torácico sin lesiones traumáticas ni destructivas evidentes.
Impresión: Nódulo pulmonar del lóbulo superior izquierdo, con aspecto sugerente de un broncocele, como medida de seguridad se podría valorar adicionalmente con PET CT, o bien realizar control precoz con tomografía. Extensa alteración de la vía aérea caracterizada por bronquiectasias de predominio en lóbulo inferior derecho, un foco de condensación periférico, y numerosos fenómenos de impactación mucosa distales.